Informe de TC de tórax
Descripción de hallazgos: Árbol traqueo-bronquial principal permeable. Cambios postquirúrgicos de lobectomías media a inferior derecha. Focos de condensación asociados a bronquiectasias y disminución de volumen en el lóbulo superior derecho y aspecto medial del lóbulo superior izquierdo, compatibles con cambios actínicos, de similar extensión que en control previo. Leve aumento de las opacidades centrolobulillares del pulmón derecho; las opacidades centrolobulillares del lóbulo inferior izquierdo están similares. Pequeño nódulo apicoposterior del lóbulo superior izquierdo de 6 mm (126), sin cambios. Leve enfisema paraseptal, sin cambios. No se observa derrame pleural. Corazón de tamaño normal. Pericardio fino. Calcificación coronaria derecha. Dilatación del tronco de la arteria pulmonar, mide 31 mm. Ateromatosis aórtica calcificada. No se identifican adenopatías hiliares o mediastínicas. Sin cambios los linfonodos intercostales bajos derechos, de hasta 10 mm. Lesiones escleróticas en el arco posterior de la 7ma costilla derecha y cuerpo vertebral de la duocécima vertebra torácica, estables. Pequeña hernia hiatal por deslizamiento.
Impresión: Opacidades centrolobulillares bilaterales, con leve aumento en lóbulo superior derecho. Leve enfisema paraseptal. Dilatación del tronco de la arteria pulmonar. Ateromatosis aortocoronaria. Pequeña hernia hiatal.